Informe de TC de tórax

Hallazgos:
Aorta torácica permeable y de calibre conservado, sin imágenes parietales espontáneamente hiperdensas ni flap de disección. Presenta placa de ateromas parietales de predominio hipodensas. Raíz aórtica de calibre normal. Orígenes de los troncos supraaórticos, tronco celiaco y arteria mesentérica superior permeables. Tronco de la arteria pulmonar de calibre normal. No se observa defecto de llene endoluminales sugerentes de trombos en las ramas principales. La imagen sugerente de pseudoaneurisma de la vena cava superior actualmente no es visible. . Corazón de tamaño normal. Linfonodos mediastínicos de tamaño normal. Vía aérea principal permeable. No se observan imágenes de condensación. Pequeño nódulo pulmonar basal izquierdo sin cambios. No se observa derrame pleural ni neumotórax. Catéter venoso yugular izquierdo con extremo en vena cava superior. Nódulos hipodensos tiroideos bilaterales. Pequeña hernia hiatal por deslizamiento.

Impresión:
Nódulo pulmonar basal izquierdo de naturaleza indeterminada, sin cambios. Nódulos tiroideos. Ateromatosis cálcica aórtica y de troncos supraaórticos.